Tomografía computada de tórax
Descripción de hallazgos: Adecuado contraste de la arteria pulmonar y sus ramas, no se observaron defectos de llenado sugerentes de trombos. Tronco de la arteria pulmonar de calibre normal. Aorta permeable y de calibre normal. Corazón de tamaño normal, no se observa derrame pericárdico. No se identificaron adenopatías. Leve derrame pleural izquierdo, con densidad de agua y sin signos de loculación. Hernia hiatal por deslizamiento, con fondo gástrico ascendido al tórax. Vía aérea principal permeable, pequeño traqueocele posterolateral derecho. No se observa focos de condensación ni nódulos pulmonares de carácter sospechoso. Tampoco lesiones óseas de carácter agresivo. Lesión focal hepática hipervascular de aproximadamente 28 mm, pudiera corresponder a un hemangioma.
Impresión: Sin evidencias de tromboembolismo pulmonar. Leve derrame pleural izquierdo. Hernia hiatal.